Hallazgos: Bronquiectasias del lóbulo medio sin cambios significativos. Tráquea y bronquios principales permeables. No se observan focos de condensación en el parénquima pulmonar. Nódulos en língula y lóbulo inferior derecho (Imágenes 138, y 208). Nódulo del lóbulo medio (imagen 198). Nódulo calcificado del lóbulo inferior izquierdo (imagen 154). Los nódulos descritos no han variado, y no se observan nuevos nódulos. Pleuras y pericardio sin alteraciones. Corazón de tamaño normal. Grandes vasos mediastínicos de calibre y trayecto normales. Leve ateromatosis aorto coronarias y de ramas supra aórticas. No se observa linfonodos mediastínicos e hiliares mayores a 10 mm. No se observa lesiones óseas destructivas. Alambres de esternorrafia impresionan continuos.
Impresión: Nódulos pulmonares bilaterales, sin cambios. Leve ateromatosis aorto coronaria y de ramas supraaórticas.